Informe de TC de tórax
Descripción de hallazgos: Vía aérea principal permeable. No se observan imágenes de condensación ni nódulos pulmonares. Hay una opacidad bien delimitada paracardíaca izquierda en la língula de 23 mm que en estudios previo correspondía a bronquiectasias agrupadas. Opacidades reticulares pulmonares bilaterales de predominio periférico y basal, asociado a bronquiolectasias por tracción y tenues opacidades en vidrio esmerilado. No se observa panalización. Algunas imágenes quísticas pulmonares aisladas, la mayor de 19 mm en el lóbulo inferior derecho. Atelectasia parcial cicatricial de lóbulo medio y língula. No se observa derrame pleural ni neumotórax. Grandes vasos mediastínicos de trayecto y calibre conservados. Corazón de tamaño conservado. Linfonodos mediastínicos de hasta 8 mm. Reservorio de quimioterapia en pared torácica anterior izquierda con catéter con extremo en vena cava superior.
Impresión: Opacidad paracardiaca izquierda que plantea como primera posibilidad un foco neumonico, pero se sugiere controlar para descartar implante. Enfermedad pulmonar difusa con elementos de fibrosis, sin cambios significativos respecto a examen previo.